INFORME DE TC DE TÓRAX
HALLAZGOS: Los pequeños nódulos pulmonares visibles en tomografía previa, no han variado de tamaño. No se han sumado otros nódulos pulmonares. Árbol traqueo bronquial principal permeable. No se observa linfonodos mediastínicos aumentados de tamaño. Escasas placas calcificadas en el arco aórtico. Cámaras cardíacas de tamaño normal. No se observa derrame pleural.